Tomografía computada de tórax
Descripción de hallazgos: Examen limitado por artefacto por movimiento respiratorio. Vía aérea principal permeable. No se observa focos de condensación. Nódulo pulmonar sólido en el segmento apical del lóbulo superior derecho (imagen 123), mide aproximadamente 11 mm. Pequeños nódulos pulmonares en relación a las cisuras de 4 mm, en el lóbulo superior derecho (imágenes 157 y 159) y en el segmento apicoposterior del lóbulo superior izquierdo. No se observa derrame pleural. Superficies pleurales lisas. Grandes vasos del mediastino permeables. La aorta ascendente se encuentra aumentada de calibre hasta 41 mm. La arteria pulmonar mide 30 mm. Corazón de tamaño conservado. Calcificaciones en el anillo mitral. Calcificaciones en arterias coronarias. Leve a moderado derrame pericárdico. No se identifica adenopatías mediastínicas. Secuelas de fracturas costales a derecha. Imagen osteoblástica de aspecto no agresivo en el sexto arco costal anterior izquierdo.
Impresión: Nódulo pulmonar derecho de naturaleza indeterminada. Leve a moderado derrame pericárdico. Dilatación de aorta ascendente. Ateromatosis coronaria.